TC de tórax
Descripción de hallazgos: Árbol tráqueo-bronquial principal permeable. Grandes vasos mediastínicos de trayecto y calibre normal. Aorta ascendente mide 27 mm. Aorta descendente mide 23 mm. Tronco de la arteria pulmonar mide 22 mm. Pulmones bien insuflados, sin imágenes de condensación ni nódulos. No se observa derrame pleural. No se observa derrame pericárdico. No se observan linfonodos mediastínicos mayores de 10 mm. Corazón de tamaño normal. Quiste renal derecho.
Impresión diagnóstica: Sin variación significativa. INFORME PACIENTE PROTOCOLO SEGÚN RECIST LESIONES TARGET No hay LESIONES NO TARGET No hay LESIONES NUEVAS No hay